TC de tórax

Hallazgos:
Árbol tráqueo-bronquial principal permeable. Pulmones bien insuflados, sin sombras de condensación. Sendos nódulos pulmonares en los segmentos del lóbulo superior derecho de hasta 5 mm. Dos nódulos en el segmento lateral del lóbulo medio de 2 mm. Otro subpleural de 4 mm en el segmento basal lateral derecho y uno paracisural de 4 mm. Tres nódulos de hasta 3 mm en el segmento anterior del lóbulo superior izquierdo. Tres nódulos de hasta 4 mm en la língula. Seis nódulos de hasta 3 mm en el lóbulo inferior izquierdo. Otros tres nódulos paracisurales izquierdos de hasta 3 mm. No se observa derrame pleural. No se observa adenopatias mediastinicas. Corazón de tamaño normal. Grandes vasos mediastínicos de trayecto y calibre normal. Calcificaciones parietales aorticas. Cambios degenerativos de la columna dorsal. Quiste óseo simple escapular izquierdo de 12 mm de diámetro mayor.

Impresión diagnóstica:
Pequeños nódulos pulmonares de naturaleza indeterminada.